DESCRIPCIÓN DE HALLAZGOS: Árbol traqueo-bronquial principal permeable. Leve engrosamiento de las paredes bronquiales. Pulmones sin imágenes de condensación ni nódulos mayores de 3 mm. Superficies pleurales y pericardio sin alteraciones. Grandes casos mediastínicos de trayecto y calibre normal. Corazón de tamaño normal. No se observan linfonodos mediastínicos aumentados de tamaño. No se observan lesiones óseas traumáticas ni destructivas evidentes en el esqueleto torácico. Leves cambios degenerativos en la columna dorsal.
IMPRESIÓN DIAGNÓSTICA: Examen sin hallazgos patológicos significativos.